TOMOGRAFÍA COMPUTADA DE TÓRAX
DESCRIPCIÓN DE HALLAZGOS: Tráquea y bronquios fuentes permeables. Algunas bronquiectasias cilíndricas bilaterales. Derrame pleural derecho moderado a extenso y leve a izquierda. Atelectasia casi completa del lóbulo inferior derecho y parcial del lóbulo inferior izquierdo. Algunas opacidades parcheadas en vidrio esmerilado pulmonares bilaterales y bandas parenquimatosas retráctiles, especialmente los lóbulos superiores, ya presentes en examen de 2012. Leve enfisema pulmonar paraseptal. Nódulo pulmonar sólido de 8 mm en el segmento basal lateral del lóbulo inferior izquierdo subpleural (imagen 233), sin cambios significativos. Grandes vasos mediastínicos de calibre conservado. Calcificaciones parietales aórticas, en troncos supraaórticos y arterias coronarias. Corazón aumentado de tamaño. No se observa derrame pericárdico. Densa calcificación de 8 mm en el tejido adiposo paracardíaco izquierdo, inespecífica. No se observa adenopatías mediastínicas según criterio de tamaño. Fracturas costales anteriores bilaterales, algunas con signos de consolidación, ninguna desplazada en forma significativa. Secuela de fractura del tercio proximal de la clavícula izquierda. Acuñamiento de los cuerpos vertebrales D6, D10, D12 y de cuerpos vertebrales lumbares, especialmente de aspecto inferior de L1. Calcificaciones perihumerales derechas. Aumento de densidad de la raíz del mesenterio. Pequeñas burbujas de gas en las partes blandas de la región supraclavicular izquierda, ¿post punción?
IMPRESIÓN: Derrame pleural bilateral mayor a derecha. Leve enfisema pulmonar. Bronquiectasias bilaterales. Fracturas vertebrales dorsales y lumbares y costales bilaterales. Signos de edema mesentérico, inespecífico.